TC de tórax

Hallazgos:
Vía aérea principal permeable. No se observa focos de condensación ni nódulos pulmonares de aspecto sospechoso. No se observa derrame pleural. Grandes vasos mediastínicos permeables y de calibre normal. Corazón de tamaño normal, no se observa derrame pericárdico. No se identifica adenopatías. Esqueleto torácico sin lesiones infiltrativas.

Impresión diagnóstica:
Sin hallazgos patológicos.